TC de tórax
Hallazgos: Bronquios principales permeables. Engrosamiento de paredes bronquiales, especialmente en las regiones centrales, con aspecto de cambios inflamatorios. Enfisema pulmonar paraseptal y centrolobulillar más evidente en las regiones superiores de ambos pulmones. En las bases pulmonares se observa un tenue aumento de densidad en vidrio esmerilado del parénquima de predominio subpleural asociado a algunas opacidades lineales, compatibles con enfermedad intersticial asociado al uso de tabaco. Pequeño nódulo pulmonar de 4 mm en el segmento antero medial del lóbulo inferior derecho. Grandes vasos de calibre y configuración normal. Ateromatosis aórtica. Corazón de tamaño normal. No se observan linfonodos hiliares o mediastínicos aumentados de tamaño. Bocio difuso. El diámetro antero posterior del istmo es de 3 cm, del lóbulo derecho 5.4 y del lóbulo izquierdo 5.3 cm. La estructura de la glándula es heterogénea, con calcificaciones gruesas en su espesor y se extiende hacia la región superior del mediastino y comprime la tráquea levemente en el sentido transversal.
Impresión diagnóstica: Enfisema pulmonar. Signos de leve enfermedad pulmonar intersticial probablemente asociada al tabaco. Ateromatosis aórtica. Bocio difuso.